TC de tórax

Antecedentes: Control de nódulo pulmonar solitario en lóbulo inferior derecho. Artritis reumatoidea. Descartar nódulo reumatoideo. Se cuenta con estudio previo del 06/03/18 para comparar.

Impresión diagnóstica:
Árbol traqueo-bronquial principal permeable con impactaciones mucosas. Ha aparecido un nódulo 4 mm en el lóbulo medio (imagen 144). Un nódulo del segmento medial del lóbulo medio ha aumentado de tamaño, medía 4 mm y mide 8 mm en este control. Una imagen nodular puntiforme en el lóbulo inferior izquierdo, actualmente mide 8 mm. En el área quirúrgica del segmento basal posterior derecho se observa aumento de tamaño nodular, mide 15 mm. El resto de los nódulos pulmonares no presentan cambios. No se observan imágenes de condensación. Bandas atelectásicas asociadas a material de sutura en el lóbulo superior derecho. Superficies pleurales y pericardio sin alteraciones. Corazón de tamaño normal. Grandes vasos mediastínicos de calibre y trayecto conservado. Algunas calcificaciones parietales del arco aórtico y aorta descendente. Adenopatía subaórtica de 10 mm en eje el corto. Pequeña hernia hiatal. Secuela de fractura del 9no arco costal derecho. No se observan lesiones óseas infiltrativas evidentes. Impresión: Nuevo nódulo en el lóbulo medio y aumento de tamaño de un nódulo del lóbulo medio y otro en el LII. Cambios postquirúrgicos en el lóbulo superior derecho y lóbulo inferior derecho, este último asociado a nódulo que ha aumentado de tamaño respecto a estudio previo. Ateromatosis aórtica. Hernia hiatal.